TC de tórax

Hallazgos:
Ha disminuido el derrame y condensación en el hemitórax derecho. Persiste leve derrame pleural izquierdo y condensación en gran parte del lóbulo inferior izquierdo. No se observan otros focos de condensación. Ateromatosis aórtico. Tubo traqueal bien situado. Corazón de tamaño normal. No se observa derrame pericárdico. Linfonodos hiliares y mediastínicos de tamaño conservado.

Impresión:
Derrame pleural izquierdo y condensación en el lóbulo inferior izquierdo.